TC de tórax
Hallazgos: Árbol traqueo-bronquial principal permeable. Cánula de traqueostomía bien situada. Pulmones regularmente insuflados. Foco de condensación a nivel del segmento posterior del LSD y algunas opacidades de relleno alveolar periféricas subpleurales en los lóbulos inferiores. Imagen nodular subpleural de 9 mm en el segmento superior del LID. Dos nódulos de 3 mm en el segmento anterior del LSI. Se observa un defecto de llene compatible con trombo a nivel de la arteria interlobar del pulmón derecho justo en el origen de la rama segmentaria basal posterior. Otro defecto se observa en arteria subsegmentaria para el segmento posterior del LII. El tronco de la arteria pulmonar mide 27 mm de diámetro y la relación VD/VI es menor a 1. No se observa derrame pleural. Grandes vasos mediastínicos de trayecto y calibre normales. Corazón de tamaño normal. No se observa derrame pericárdico. No se observan linfonodos mediastínicos aumentados de tamaño. Sonda enteral avanzada hasta el estómago. Esqueleto torácico sin lesiones.
Impresión: Compatible con TEP sin signos de sobrecarga derecha. Foco de condensación del LSD que puede corresponder a infarto/hemorragia secundario al TEP. Nódulos pulmonares de naturaleza indeterminada.